TC de tórax

Hallazgos:
Vía aérea central permeable. Se ha desarrollado extensa colección pleural polilobulada, heterogénea con áreas de densidad hemática, que ocupa gran parte de la periferia del hemicampo derecho, y que determina atelectasia casi completa del LSD y del LID. Es parcialmente caracterizable en este estudio no contrastado, mide aproximadamente 79 x 75 x 85 mm en los ejes anteroposterior, transverso y cefalocaudal. También ha progresado el hidroneumotórax derecho, actualmente severo, con significativo aumento del componente aéreo. Se ha retirado el catéter tipo pigtail y se ha instalado un tubo de drenaje pleural con extremo distal en receso costofrénico posterior derecho. Resolución casi completa del derrame pleural izquierdo, actualmente laminar. También han disminuido significativamente los focos neumónicos izquierdos, persistiendo uno de LII de menor tamaño. Ha aparecido leve derrame pericárdico. Algunas adenopatías mediastínicas de similar tamaño. Resto sin cambios significativos que consignar.